TC DE TÓRAX
HALLAZGOS: Árbol traqueo-bronquial principal permeable. Pulmones sin imágenes de condensación. Nódulo pulmonar de 5 mm, subpleural en segmento posterior de lóbulo superior derecho (imagen 73), otro de 2 mm en segmento anterior del lóbulo superior derecho (imagen 59). Nódulo de 5 mm en el lóbulo medio (imagen 154). Nódulo perivascular de 10 mm, poligonal, en segmento basal lateral del lóbulo inferior derecho, posiblemente linfonodo intra pulmonar. Leve retículo periférico bilateral, asociado a mínimas bronquiolectasias por tracción. Superficies pleurales y pericardio sin alteraciones. Corazón de tamaño normal. Grandes vasos de trayecto y calibre normales. Leve ateromatosis cálcica del arco aórtico y troncos supraaórticos. No se observan placas cálcicas en aorta ascendente. Moderada esclerosis de la válvula aórtica (Calcio valvular: 970,4 UA). No se observa adenopatías mediastínicas. Fracturas con signos de consolidación en la unión costocondral de la 5° y 6° costilla derecha. No se observa contacto directo de la cara posterior del esternón con grandes vasos mediastino o corazón, existiendo un plano de clivaje adiposo a este nivel.
IMPRESIÓN: Moderada esclerosis valvular aórtica. Leve ateromatosis cálcica del arco aórtico y troncos supraaórticos. Signos de enfermedad pulmonar intersticial, con mínimos elementos de fibrosis. Nódulos pulmonares derechos de naturaleza indeterminada, uno de ellos de 10 mm posible linfonodo intrapulmonar, se sugiere controlar en 6 meses con tomografía. Fracturas costales derechas con signos de consolidación.